Hallazgos: Árbol tráqueo-bronquial principal permeable. Nódulo de 3 mm de diámetro en el segmento apical del lobulo superior derecho, sin cambios. Grandes vasos mediastínicos de trayecto y calibre normal. No se observa derrame pleural. No se observa linfonodos mediastínicos aumentados de tamaño. Corazón de tamaño normal. Ascenso de la cúpula frenica derecha secundario a ascitis. Catéter de quimioterapia en vena cava superior.
Impresión diagnóstica: Pequeño nodulo de naturaleza indeterminada en el lobulo superior derecha, sin cambios.